Tomografía computada de tórax

Hallazgos:
Vía aérea principal permeable. No se observa imágenes de condensación. Escasas opacidades centrolobulillares en vidrio esmerilado en el lóbulo superior izquierdo y lóbulos inferiores. Atelectasia plana bibasal No se observa derrame pleural ni neumotórax. Grandes vasos mediastínicos permeables y de configuración normal. Corazón de tamaño normal. Linfonodo paratraqueal inferior de 10 mm.

Impresión:
Tenues opacidades en vidrio esmerilado, que pueden ser de origen inflamatorio-infeccioso.